Antecedentes clínicos:
CA gástrico tratado.

Descripción de hallazgos:
Tráquea y bronquios permeables, de calibre conservado. Parénquima pulmonar sin nódulos sospechosos. Han regresado los focos de relleno alveolar y en vidrio esmerilado visualizados en la base del hemitórax izquierdo en el estudio anterior. Escasas densidades lineales irregulares en la base izquierda adyacentes a la superficie pleural, de aspecto secuelar. Superficies pleurales normales, sin derrame Corazón y grandes vasos sin cambios. No se observan linfonodos hiliares o mediastínicos aumentados de tamaño. No se identifican lesiones óseas.

Impresión diagnóstica:
Examen sin hallazgos sugerentes diseminación de su enfermedad del tórax. Regresión de los focos de relleno alveolar visualizados en estudio previo.